HALLAZGOS: Tráquea y bronquios principales permeables y de calibre conservado. En ambos pulmones se observa un compromiso de aspecto intersticial difuso caracterizado por opacidades lineales irregulares de predominio periférico, asociado a aumento de densidad en vidrio esmerilado y algunas zonas de panalización y bronquiectasias por tracción. Las zonas de panalización tienen una distribución parcheada y no alcanzan los senos costofrénicos posteriores. No se observan nódulos ni signos de atrapamiento aéreo. Quiste pulmonar de mayor tamaño, aislado en el lóbulo inferior derecho de 1.4 cm. No se visualizan nódulos pulmonares. Grandes vasos de configuración y calibre conservado. Corazón de tamaño normal. Linfonodos mediastínicos aumentados de tamaño, el mayor de ellos de 2.2 cm. en la región paratraqueal derecha. Superficies pleurales normales, sin derrame. Glándulas suprarrenales sin alteraciones.
IMPRESIÓN: Hallazgos compatibles con enfermedad pulmonar intersticial difusa con fibrosis. Sus características tomográficas no son típicas de neumonía intersticial usual. Adenopatías mediastínicas que posiblemente están en el mismo contexto de su enfermedad intersticial.